Tomografía computada de tórax
Descripción de hallazgos: Árbol traqueo-bronquial principal permeable. No se observa imágenes de condensación. Signos de segmentectomía apical del lóbulo superior derecho. Opacidad nodular en vidrio esmerilado de 16 mm en segmento anterior del lóbulo superior izquierdo (imagen 88) y opacidad en vidrio esmerilado lingular paracisural de 17 mm (imagen 160), ambos sin variación significativa de tamaño. Nódulo en vidrio esmerilado de 8 mm en segmento superior del lóbulo inferior izquierdo (imagen 87), sin variación significativa. Nódulos en vidrio esmerilado de 5 mm en segmento anterior (imagen 98) y de 4 mm en segmento apicoposterior de lóbulo superior izquierdo (imagen 73), sin cambios. Nódulos sólidos de 2 mm en segmento lateral del lóbulo medio (imagen 142), que antes medía 3 mm, y en segmento basal lateral del lóbulo inferior derecho que mide 4 mm,(imagen 193), sin cambios. No se observan otros nódulos pulmonares. Granuloma calcificado de 3 mm en segmento medial del lóbulo medio. Superficies pleurales y pericardio sin alteraciones. Corazón de tamaño normal. Grandes vasos mediastínicos de trayecto y calibre normales. Ateromatosis calcica aórtica y coronaria. No se observan linfonodos mediastínicos aumentados de tamaño. Esqueleto torácico sin lesiones traumáticas o destructivas. Nódulo hipodenso tiroideo en el istmo de 17 mm. Quiste exofítico renal derecho simple de 48 mm.
Impresión diagnóstica: Nódulos pulmonares subsólidos izquierdos, sin variación de tamaño con respecto a estudio previo. Ateromatosis cálcica aortocoronaria. Nódulo tiroídeo estable. Quiste renal simple